TOMOGRAFÍA COMPUTADA DE TÓRAX
HALLAZGOS: Tráquea y bronquio derecho permeable, tubo traqueal con extremo posicionado a bronquio derecho. Bronquio izquierdo, ocupado con material hipodenso. Catéter de arteria pulmonar yugular derecho, con extremo en la arteria pulmonar principal ipsi lateral. Vía venosa subclavia izquierda y catéter yugular izquierdo, sin cambios de posición. Cambios post quirúrgicos de recambio de válvula aórtica y tubo de aorta ascendente hasta el arco distal con algunas burbujas de gas que ya estaban presentes en el examen previo. Colección hemática en mediastino anterior algo mayor que en estudio previo. Colección con densidad hemática pericárdica izquierda de 5 cm de espesor aproximadamente, sin cambios significativos. Neumotórax bilateral laminar, algo mayor a derecha. Persiste derrame pleural izquierdo. Atelectasia del lóbulo inferior derecho, y de casi la totalidad del lóbulo inferior izquierdo y lóbulo medio. Persiste la dilatación de la aorta descendente con compresión del bronquio izquierdo y de la aurícula izquierda. Ha disminuido el líquido peri hepático y peri esplénico. Enfisema del tejido celular subcutáneo de la pared toráco abdominal derecha. Tubos de drenaje pleural y mediastínicos ingresando por la región subxifoidea bilaterales.
IMPRESIÓN: Cambios post quirúrgicos de cirugía reciente. Persiste el derrame pericárdico izquierdo hemático, de similar cuantía. Persiste el derrame pleural izquierdo. Atelectasia del lóbulo inferior derecho de la língula y gran parte del lóbulo inferior izquierdo, imagen de tapón mucoso en bronquio izquierdo. Dilatación severa de la aorta descendente torácica. Neumotórax laminar.